HALLAZGOS: Árbol tráqueo-bronquial principal permeable. Pulmones bien insuflados, sin imágenes de condensación. Nódulo benigno calcificado de 2 mm en el segmento superior del lóbulo inferior derecho. Grandes vasos mediastínicos de trayecto y calibre normal. No se observa derrame pleural ni pericárdico. No se observa linfonodos mediastínicos aumentados de tamaño. Corazón de tamaño normal. Esqueleto óseo sin lesiones destructivas ni infiltrativas.
IMPRESIÓN DIAGNÓSTICA: Examen sin hallazgos de significado patológico.